TC DE TÓRAX

HALLAZGOS:
Árbol traqueo-bronquial principal permeable. No se observa imágenes de condensación. Nódulo solido de 5 mm en el segmento posterior del lóbulo superior derecho (imagen 111). Dos nódulos de 3 mm paracisurales derechos (imagen 172). Nódulo solido de 3 mm en el segmento lateral del lóbulo medio (imagen 179). Nódulo subpleural de 3 mm en el segmento basal posterior del lóbulo inferior derecho (imagen 211) Nódulo subpleural de 3 mm en el segmento apicoposterior del lóbulo superior izquierdo (imagen 95) Superficies pleurales y pericardio sin alteraciones. Corazón de tamaño normal. Grandes vasos mediastínicos de calibre y trayecto normales. Como variante anatómica, se observa una arteria vertebral izquierda que se origina directamente del cayado aórtico. No se observa linfonodos mediastínicos aumentados de tamaño. Esqueleto torácico sin lesiones traumáticas ni destructivas evidentes.

IMPRESIÓN:
Nódulos pulmonares bilaterales, de naturaleza indeterminada.